TC de tórax

Hallazgos:
Árbol traqueo bronquial principal permeable. Grandes vasos mediastínicos de trayecto y calibre normal. Ateromatosis cálcica aórtica. Ascenso del hemidiafragma derecho. Bandas atelectásicas basales derechas. Pulmones sin imágenes de condensación. Enfisema centro lobulillar en segmentos superiores de ambos lóbulos inferiores. No se observa derrame pleural. No se observan linfonodos mediastínicos aumentados de tamaño. Corazón de tamaño normal. No se observan lesiones óseas.

Impresión:
Enfisema centro lobulillar en segmentos superiores de lóbulos inferiores bilateral. Ascenso del hemidiafragma derecho, bandas atelectásicas basales derechas. Ateromatosis cálcica aórtica.